Informe de TC de tórax

Hallazgos:
Tronco de la arteria pulmonar adecuadamente contrastado y permeable, mide aproximadamente 24 mm. No se observan defectos de llene en sus ramas principales ni segmentarias. Corazón de tamaño normal. No se observan trombos intracavitarios. Árbol traqueo bronquial principal permeable y de calibre normal. Pulmones sin sombras de condensación ni nódulos. Grandes vasos mediastínicos permeables y de calibre normal. No se observan linfonodos mediastínicos aumentados de tamaño. Finas bandas atelectásicas bibasales.

Impresión:
Examen negativo para TEP.